Tomografía computada de tórax
Hallazgos: Tráquea y bronquios principales permeables, con algunas secreciones en la tráquea. Leve engrosamiento difuso de las paredes bronquiales. Moderado enfisema centrolobulillar y paraseptal de predominio en lóbulos superiores y algunos quistes pulmonares pequeños. Tenue opacidad en vidrio esmerilado difusa en el lóbulo medio y en lóbulos inferiores. No se observa focos de condensación ni nódulos pulmonares de aspecto sospechoso. Finas bandas atelectásicas en lóbulo medio y língula. Superficies pleurales y pericardio sin alteraciones. Corazón de tamaño normal. Calcificaciones en arterias coronarias. Grandes vasos mediastínicos de trayecto y calibre normales. Ateromatosis parcialmente calcificada aórtica. Linfonodos subaórticos o de hiliares bilaterales levemente aumentados de tamaño hasta 13 mm. Linfonodos subcarinales con una pequeña calcificación. Esqueleto torácico sin lesiones. Tiroides presenta crecimiento de tamaño difuso, con múltiples nódulos bilaterales, determina leve disminución de calibre de la tráquea. Lesiones focales hepáticas hipervascular pequeña de 9 mm en el segmento VIII y hipodensa de aspecto quístico de 40 mm en el segmento VII. El riñón derecho presenta adelgazamiento acentuado del parénquima e imágenes quísticas en el seno renal y en la pelvis, que pueden corresponder a hidronefrosis, quistes parapiélicos.
Impresión: Enfisema pulmonar y signos de enfermedad pulmonar difusa relacionada a nivel hábito tabáquico tipo neumonía descamativa (DIP). Adenopatías hiliares y mediastínicas, inespecíficas. Ateromatosis aórtica y coronaria. Bocio nodular.